TC de tórax

Hallazgos:
Árbol tráqueo bronquial principal permeable. Nódulo sólido de 9 mm de diámetro de contorno irregular, en el segmento basal posterior del lóbulo inferior derecho, en situación paravertebral, contactando la superficie pleural. Ha aumentado discretamente de tamaño. Persisten opacidades lineales irregulares y periféricas en el aspecto anterior del lóbulo superior izquierdo asociado, de aspecto secuelar, posiblemente post actínico. Banda atelectásica basal izquierda, sin cambios. No se identifica derrame pleural. Grandes vasos de trayecto y calibre normal. Catéter venoso en su extremo distal en el tronco braquicefálico izquierdo. No se identifican signos de trombosis. Corazón de tamaño normal. No se observan linfonodos mediastínicos e hiliares aumentados de tamaño. No se identifican lesiones óseas traumáticas ni destructivas. Espondilosis dorsal. Persiste aumento de densidad del tejido mamario izquierdo, sin variaciones significativas.

Impresión:
Nódulo pulmonar del lóbulo inferior derecho de aspecto sospechoso. Cambios post actínicos periféricos del lóbulo superior izquierdo, sin cambios.